TC de tórax
Hallazgos: Árbol traqueo-bronquial principal permeable. Bronquiectasias cilíndricas y en menor grado quísticas y varicosas, con escasas bronquiolectasias en ambos pulmones, de distribución predominante en lóbulos superiores y en segmentos superiores de los lóbulos inferiores. Pulmones sin imágenes de condensación. Escasos nódulos pulmonares calcificados bilaterales, benignos. Opacidades pleuropulmonares apicales bilaterales de aspecto cicatricial. Mínimo enfisema paraseptal. Atelectasia subsegmentaria lingular. Superficies pleurales y pericárdica sin alteraciones. Leve cantidad de líquido en el saco pericárdico. Corazón de tamaño normal. Aorta elongada con leve dilatación del arco distal y de su porción descendente intratorácica de hasta 35 mm. Placas de ateroma parcialmente calcificadas, algunas de ellas de superficie irregular en el arco aórtico, aorta descendente y troncos supraaórticos. Ateromatosis coronaria. Resto de los grandes vasos mediastínicos de calibre normal. No se observa linfonodos mediastínicos aumentados de tamaño. Algunos linfonodos retrotraqueales de hasta 6 mm. Esqueleto torácico sin lesiones destructivas ni infiltrativas evidentes. Pequeña hernia hiatal. Áreas de esteatosis focal hepática. Dilatación de la vía biliar intra y extrahepática, en el colédoco mide 9 mm, afinándose hacia distal. Quistes renales izquierdos.
Impresión: Examen sin evidencias de diseminación torácica. Bronquiectasias bilaterales. Leve dilatación de arco aórtico y porción intratorácica de la aorta descendente. Ateromatosis aortocoronaria y de troncos supraaórticos. Pequeña hernia hiatal.